TC de tórax
Hallazgos: Se compara con examen de Julio del 2012. Árbol tráqueo-bronquial principal permeable. Grandes vasos mediastínicos de trayecto y calibre normal. Pulmones bien insuflados, sin imágenes de condensación. No se observa el nódulo del segmento anterior del LSD ni el del segmento apicoposterior del LSI. Persisten nódulos ubicados en el segmentos apical del LSD, de 3 mm y segmento lateral del LII de 4 mm. No se observa derrame pleural. No se observa linfonodos mediastínicos aumentados de tamaño. Corazón de tamaño normal.
Impresión diagnóstica: En relación a examen de Julio del 2012 se observa desaparición de nódulos pulmonares en lóbulos superiores LSI. El resto de los nódulos permanecen estables.